Informe de TC de tórax

Hallazgos:
Traquea y bronquios permeables, de calibre normal. Parénquima pulmonar de estructura normal, sin focos de condensación ni nódulos sospechosos. Superficies pleurales normales, sin derrame. Grandes vasos del mediastino de trayecto y calibre normal. Extensas calcificaciones en el territorio arterial coronario. Corazón de tamaño normal. No se observan adenopatías hiliares o mediastínicas. No se observan lesiones óseas destructivas o infiltrativas. En particular el esternón es de morfología y patrón tomográfico conservado. Partes blandas sin evidencia de colecciones o procesos expansivos. Pequeña imagen lineal en el tejido subcutáneo pre-esternal que nace a la altura de la unión del manubrio esternal con el cuerpo, con leve aumento de atenuación del tejido adiposo periesternal más destacado hacia posterior, de aspecto inflamatorio.

Impresión:
Cambios inflamatorios periesternales. Extensa enfermedad aterosclerótica coronaria.